Tomografía computada de tórax
Descripción de hallazgos: Examen en expiración con artefactos de movimiento lo que deteriora la calidad de la imagen. Pulmones presentan focos de relleno alveolar parcheadas sumado a áreas en vidrio esmerilado a nivel del segmento apical del lóbulo superior izquierdo, língula, posterior del lóbulo inferior izquierdo y derecho. Engrosamiento lineal de los septos intra e intralobulillar bilateral. Retículo periférico bilateral que es más evidente en las regiones medias-superiores y que parece extenderse a la regiones basales. Derrame pleural leve bilateral que puede representar congestión pulmonar. Adenopatías paratraqueales inferiores de hasta 11 mm. Adenopatías hiliares izquierdas de 10 mm. Adenopatías retrocrurales de hasta 13 mm. Linfonodos calcificados paratraqueales, subcarinales y axilares izquierdos. Cardiomegalia, aumento de tamaño biauricular. Engrosamiento y calcificaciones en la válvula aórtica. Además se observa una formación nodular hipodensa de 7 mm de diámetro en relación a la unión de las valvas derecha e izquierda. Grandes vasos de tamaño y calibre conservado. Esqueleto torácico sin lesiones infiltrativas. Cambios degenerativos cervicales bajos y dorsales multisegmentarios. Sonda enteral con extremo distal en estómago.
Impresión diagnóstica: Focos de condensación bilaterales que pueden corresponder a neumonía. Signos sugerentes de enfermedad pulmonar intersticial. Adenopatías mediastínicas de aspecto reactivo. Cardiomegalia. Valvulopatía aórtica con engrosamiento valvular de aspecto nodular. Se sugiere considerar estudio dirigido.